Informe de TC de tórax
Descripción de hallazgos: Adecuada opacificación de la arteria pulmonar y sus ramas. Dilatación y defecto de llene central en la rama para el segmento basal anteromedial del lóbulo inferior izquierdo compatible con trombo. El tronco de la arteria pulmonar mide 24 mm. Cámaras cardíacas de tamaño aumentado, a expensas de aurícula derecha, con relación VD/ VI, menor a 1. Restantes vasos mediastínicos de trayecto y calibre conservados. Ateromatosis calcificada del arco aórtico y aorta descendente. Ateromatosis calcificada de los vasos supraaórticos. Catéter venoso yugular derecho con extremo distal en vena cava superior. No se observa linfonodos mediastínicos aumentados de tamaño. Árbol traqueo- bronquial principal permeable. Foco en vidrio esmerilado en segmento apical del lóbulo superior derecho, asociado a opacidad nodular de 6 mm, no visibles en estudio previo. Nódulos pulmonares menores de 4 mm sin cambios. Enfisema pulmonar centrolobulillar leve. Atelectasias bibasales. Leve derrame pleural bilateral, mayor a izquierda, no visible en estudio previo. Fracturas parcialmente consolidadas de los arcos anteriores tercera y cuarta costilla y del arco póstero- lateral de la quinta costilla derecha. Sonda enteral con extremo distal en abdomen. Tiroides aumentada de tamaño a expensas de lóbulo derecho, que presenta nódulos hipodensos.
Impresión: Tromboembolismo pulmonar segmentario del lóbulo inferior izquierdo sin signos de sobrecarga ventricular derecha. Aparición de foco en vidrio esmerilado y opacidad nodular en el lóbulo superior derecho que puede ser de origen inflamatorio. Leve derrame pleural bilateral, no visible en estudio previo. Leve enfisema pulmonar. Cardiomegalia. Bocio.